TC de tórax
Hallazgos: Árbol traqueo bronquial principal permeable. No se identifican focos de condensación. Algunas atelectasias subsegmentarias bibasales. Múltiples nodulares pulmonares de distribución al azar de similar cantidad que en examen previo. Algunos de ellos de mayor tamaño, por ejemplo nódulo de 20 mm en segmento basal medial del lóbulo inferior derecho, medía 17 mm en examen previo. El resto de los nódulos no presenta cambios. Pleura y pericardio sin alteraciones. Corazón de tamaño normal. Grandes vasos mediastínicos de trayecto y calibre conservado. No se identifican linfonodos mediastínicos aumentados de tamaño. Cambios quirúrgicos y clips metálicos cervical anterior. No se observan evidentes masa con este estudio sin uso de contraste. Quistes hepáticos. Foco esclerótico en el cuerpo vertebral de T4, sin cambios respecto a examen previo, impresiona foco de enostosis. No se observan otras lesiones traumáticas ni destructivas evidentes. Hernia de la línea alba.
Impresión: Nódulos pulmonares bilaterales, estables, excepto unos basal medial derecho que presenta un leve aumento de tamaño al comparar con estudio previo. Cambios quirúrgicos cervicales.